Tomografía computada de tórax

Descripción de hallazgos:
Árbol traqueo bronquial permeable. No se observa imágenes de condensación, ni nódulos de aspecto sospechoso. Nódulos calcificados bilaterales, benignos. Bandas atelectásicas bibasales. No se observa derrame pleural. Engrosamientos pleurales apicales, inespecíficos. Corazón de tamaño normal. Pericardio sin alteraciones. Calcificaciones en arterias coronarias. Grandes vasos mediastínicos de trayecto y calibre conservado. Calcificaciones parietales aórticas. Linfonodos mediastínicos calcificados. No se observa adenopatías hiliares ni mediastínicas. No se identifica nódulos en el mediastino anterior. Esqueleto óseo torácico, sin evidencias de lesiones traumáticas ni destructivas. Pequeña hernia hiatal por deslizamiento.

Impresión diagnóstica:
Ateromatosis aortocoronaria. Pequeña hernia hiatal por deslizamiento